Tomografía computada de tórax
Descripción de hallazgos: Vía aérea central permeable. Escasas secreciones traqueales. No se observan focos de condensación ni nódulos sospechosos. Atelectasias subsegmentarias del lóbulo inferior izquierdo y fina banda atelectásica basal derecha. Finas opacidades lineales basales subpleurales en porción declive, posiblemente reflejando fenómenos hipoventilatorios. Superficies pleurales y pericardio sin alteraciones. Corazón de tamaño normal. Grandes vasos mediastínicos de trayecto y calibre normal. No se observan adenopatías mediastínicas, hiliares ni axilares. Esqueleto torácico sin lesiones traumáticas ni destructivas evidentes.
Impresión: Estudio sin evidencia de diseminación torácica de primario conocido.